Informe de TC de tórax

Descripción de hallazgos:
Árbol traqueo-bronquial principal permeable. Parénquima pulmonar sin imágenes de condensación. Nódulos sólidos paracisurales de hasta 5 mm en los segmentos medial del LM, superior del LID y superior del LII, sugerentes de linfonodos. Nódulo calcificado de 3 mm en el segmento superior del LII, benigno. Quiste pulmonar de 8 mm en el segmento superior del LID. No se observan linfonodos mediastínicos aumentados de tamaño. Hernia hiatal por deslizamiento, con engrosamiento difuso de la pared del segmento gástrico intratorácico con pérdida de la diferenciación esófago-gástrica. Corazón de tamaño normal. Pericardio sin alteraciones. Grandes vasos mediastínicos de trayecto y calibre normales, permeables. Ateromatosis calcificada de arterias aorta y sus ramas supraaórticas y coronarias. No se observa derrame pleural. Mínimos cambios degenerativos de columna dorsal.

Impresión:
Hernia hiatal por deslizamiento con engrosamiento parietal de la porción intratorácica del estómago, compatible con diagnóstico de referencia. Ateromatosis aortocoronaria.